Tomografía computada de tórax
Antecedentes: Enfermedad de Ehlers Danlos. Disección aórtica tratada con endoprótesis el año 2008.
Descripción de hallazgos: La raíz aórtica se observa levemente dilatada, mide 40 mm. y medía 37 mm el año 2012. Aorta ascendente de trayecto y calibre conservado. Endoprótesis desde cayado aórtico a la aorta descendente, permeable, de calibre conservado y sin signos de complicación. Esta cubre el origen de la arteria subclavia izquierda la cual se observa trombosada en su región proximal sin embargo permeables a la altura de la emergencia de la arteria vertebral. Persiste una dilatación de la arteria subclavia derecha proximal con un diámetro de hasta 25 mm en este control. Medía 24 mm en el control anterior y 21 mm el año 2012. El resto de la vasos supraaórticos se observan de calibre conservado. Arterias coronarias permeables. Corazón de tamaño normal. En el parénquima no se observan focos de condensación. Pequeña opacidad nodular subpleural en el lóbulo superior izquierdo (imagen 52) sin cambio en los controles. Esteatosis hepática difusa.
Impresión: Endoprótesis de aorta torácica sin signos de complicación. Dilatación aneurismática de la arteria subclavia derecha proximal, mayor que en estudios previos. Leve dilatación de la raíz aórtica..